Informe de TC de tórax
Descripción de hallazgos: Árbol traqueo-bronquial principal permeable. Campos pulmonares sin imágenes de condensación ni nódulos. Engrosamiento septal difuso, asociado a aéreas de atenuación en vidrio esmerilado, que puede estar en contexto de edema intersticial Enfisema centrolobulillar leve de predominio en ambos ápices. Superficies pleurales y pericardio sin alteraciones. Corazón de tamaño aumentado. Calcificaciones en plano valvular mitral y aórtico. Tronco de la arteria pulmonar de calibre aumentado, mide 32mm. Ateromatosis de aorta torácica y coronarias. Adenopatías mediastínicas para traqueales inferiores bilaterales de hasta 12mm. Espondilosis dorsal y fractura por aplastamiento del cuerpo vertebral T12. En porciones visibles del abdomen se observa cálculo vesicular calcificado, de aproximadamente 25mm..
Impresión: Engrosamiento septal y opacidades en vidrio esmerilado, que puede ser secundario a edema intersticial. Dilatación del tronco de la arteria pulmonar, que puede estar en contexto de hipertensión pulmonar. Cardiomegalia. Adenopatías mediastínicas inespecíficas. Enfisema pulmonar. Ateromatosis de aorta torácica y coronarias. Calcificaciones en plano valvular mitral y aórtico. Fractura por aplastamiento del cuerpo vertebral T11. Colelitiasis.